Hallazgos: Tráquea y bronquios principales permeables. No se identifican imágenes de condensación ni nódulos pulmonares sospechosos. Bandas atelectásicas bibasales, mayores a izquierda. Superficie pleural y pericardio sin alteraciones. Distancia mínima de la pared posterior del esternón al VD de 15 mm. Aorta torácica de calibre conservado en todos sus segmentos .Placas calcificadas aórticas, con leve- moderada cantidad en aorta ascendente. Calcificaciones en el plano valvular aórtico. Troncos supraaórticos de configuración habitual, con leve ateromatosis cálcica en sus orígenes. Restantes grandes vasos mediastínicos de calibre normal. Corazón de tamaño normal. Extensas calcificaciones en vasos coronarios. No se identifican adenopatías mediastínicas. Esqueleto torácico sin lesiones infiltrativas evidentes. Visualización parcial de lesión renal derecha con densidad líquida, posiblemente quística. Estómago modificado quirúrgicamente y hernia hiatal por su deslizamiento.
Impresión: Ateromatosis aórtica y de vasos supraaórticos. Enfermedad ateromatosa coronaria. Hernia hiatal.